TC DE TÓRAX
HALLAZGOS: Examen limitado por movimiento respiratorio y adquisición en espiración. Tráquea permeable. Persiste condensación y atelectasia parcial de los lóbulos inferiores. Pequeño foco de relleno alveolar en la periferia de la língula. Leve derrame pleural bilateral mayor a derecha, de similar cuantía que en examen previo. No se observa neumotórax. Imagen hipodensa excéntrica en vena braquiocefálica izquierda que puede corresponder a trombo. Tronco de la arteria pulmonar aumentado de calibre, mide 36 mm. Restantes estructuras del mediastino no muestran variaciones significativas. Catéter yugular interno derecho con extremo en aurícula derecha. Sonda enteral con extremo infradiafragmático. Pequeña hernia hiatal por deslizamiento.
IMPRESIÓN: Condensación y atelectasia parcial de los lóbulos inferiores y leve derrame pleural bilateral sin variaciones significativas. Aumento de calibre del tronco de la arteria pulmonar. Imagen sugerente de trombosis de la vena braquiocefálica izquierda.